Tomografía computada de tórax
Hallazgos: Árbol tráqueo-bronquial principal permeable. Pulmones bien insuflados, con tubo de pelurostomía con extremo en ápice izquierdo y mínima cantidad de neumotórax residual. Pequeña bula subpleural derecha de 8 mm, hallazgo incidental. Pequeña condensación atelectásica basal izquierda. No se observan nódulos sospechosos. No se observa derrame pleural. No se observa linfonodos mediastínicos aumentados de tamaño. Grandes vasos mediastínicos de trayecto y calibre normal. Corazón de tamaño normal. Fractura incompleta del arco anterior de la 5ª izquierda.
Impresión diagnóstica: Tubo de pelurostomía izquierdo asociado a mínima cantidad de neumotórax residual. Pequeña condensación atelectásica basal izquierda. Fractura costal izquierda.